Informe de TC de tórax
Hallazgos: Examen técnicamente adecuado, con buena opacificación de la arteria pulmonar y sus ramas. No se observan defectos de llene en el árbol arterial pulmonar compatibles con trombos. Tronco de la arteria pulmonar de 30 mm de diámetro. Cámaras cardiacas de tamaño conservado, con relación VD/VI < 1. Mínimas calcificaciones coronarias. Leve ateromatosis aórtica y en origen de arteria subclavia izquierda. El resto de los grandes vasos mediastínicos no muestran alteraciones. No se observan linfonodos mediastínicos aumentados de tamaño. Superficies pleurales y pericardio sin alteraciones. Estabilidad de las nódulos pulmonares ya conocidos. A modo ejemplo, el nódulo sólido en el segmento superior de lóbulo inferior derecho mide 4 mm (imagen 120) y el nódulo en el lóbulo medio, mide 2 mm (imagen 103). No han aparecido nuevos nódulos. Atelectasias subsegmentarias en lóbulo medio, língula y ambos lóbulos inferiores, sin cambios significativos. Leve enfisema paraseptal, sin cambios El resto del estudio no muestra nuevos hallazgos significativos que consignar.
Impresión: Examen sin evidencias de tromboembolismo pulmonar. Dilatación del tronco de la arteria pulmonar, que podría estar en contexto de hipertensión pulmonar. Nódulos pulmonares estables.